INFORME DE TC DE TÓRAX

HALLAZGOS:
Traquea y bronquios principales de calibre normal. Secreciones en el lumen traqueal. No se observan bronquiectasias. Discreto enfisema centrolobulillar. Granuloma calcificado en el lóbulo inferior derecho. En el pulmón izquierdo se observan dos pequeños nódulos no mayores de 3 mm, uno paracisural y otro en el segmento superior del lóbulo inferior. Leve derrame pleural bilateral, mayor a derecha. Grandes vasos de configuración y calibre normal. Ateromatosis aórtica y de arterias coronarias. Corazón de tamaño normal. Linfonodos hiliares y mediastínicos de tamaño normal. Glándulas suprarrenales sin alteración.

IMPRESIÓN:
Examen sin hallazgos sugerentes de neoplasia intratorácica. Enfisema pulmonar. Pequeños nódulos pulmonares de aspecto tomográfico indeterminado. Leve derrame pleural bilateral. Ateromatosis aórtica y de arterias coronarias.